HALLAZGOS: Se logra adecuado contraste a nivel de arteria pulmonar y ramas segmentarias. Arteria pulmonar a nivel de la bifurcación alcanza los 36 mm., como signo de hipertensión pulmonar. Gran defecto central de llene de la arteria pulmonar izquierda y pequeño de la arteria pulmonar derecha, con compromiso de arterias para ambos segmentos anteriores, segmento apical derecho y segmentos basales bilaterales. Cámaras cardiacas de tamaño normal, sin desviación de septo y con relación VD/VI menor a 1. No se visualiza derrame pericárdico. Grandes vasos mediastínicos de trayecto y calibre normal. Árbol tráqueo-bronquial principal permeable. Pulmones regularmente insuflados, sin imágenes de condensación. Areas de atenuación en vidrio esmerilado bilaterales. Atelectasias de los segmentos basales bilaterales. Leve derrame pleural bilateral, mayor a izquierda.. No se observa linfonodos mediastínicos aumentados de tamaño.
IMPRESIÓN DIAGNÓSTICA: Tromboembolismo pulmonar bilateral.